Tomografía computada de tórax

Hallazgos:
Árbol traqueo-bronquial principal permeable. Pulmones adecuadamente insuflados, sin imágenes de condensación ni nódulos. Atelectasias subsegmentarias bibasales. Superficies pleurales y pericardio sin alteraciones. Corazón de tamaño normal.z< Grandes vasos mediastínicos de trayecto y calibre normales. No se observan linfonodos mediastínicos aumentados de tamaño. Esqueleto torácico sin lesiones traumáticas ni infiltrativas evidentes. Incidentalmente lesión focal hepátca de 26mm de diámetro con realce periférico, algo nodular, no caracterizable en este estudio dirigido a tórax.

Impresión:
Examen negativo para TEP. Lesión focal hepática derecha, se sugiere estudio con TC o RM trifásico para mejor caracterización. Puede corresponder a un hemangioma, entre otras posibilidades. Esteatosis hepatica difusa